Informe de TC de tórax
Hallazgos: Tráquea y bronquios permeables. El nódulo ubicado en el lóbulo medio no presenta cambios al comparar con estudio anterior. No se observan otros nódulos. No se observa derrame pleural. Corazón y grandes vasos sin cambios. Pericardio sin alteraciones. Linfonodos hiliares y mediastínicos normales. Glándula tiroides de estructura levemente heterogénea. No se observa lesiones óseas destructivas. Imágenes escleróticas en relación al pedículo izquierdo de T8, sin cambios respecto a TC de octubre de 2013. Reservorio en pared torácica anterior derecha.
Impresión: Nódulo pulmonar derecho estable al comparar con estudio anterior.